TC de tórax

Hallazgos:
Regular opacificación de la arteria pulmonar y sus ramas, lo que dificulta la interpretación. No se observan evidentes defectos de llene el circulación pulmonar que sugieran trombos. Tronco de la arteria pulmonar de 29 mm de diámetro. Cámaras cardiacas de tamaño conservado, con relación VD/VI < 1. Grandes vasos mediastínicos sin alteraciones. No se observan linfonodos mediastínicos aumentados de tamaño. Derrame pleural bilateral, mayor a izquierda, que ha aumentado en comparación con el examen previo No se observan focos de condensación, nódulos pulmonares sospechosos ni neumotórax. Atelectasia de los segmentos basal posterior y basal lateral en ambos lóbulos inferiores. Árbol traqueo-bronquial principal permeable. Esqueleto torácico sin lesiones. Catéter venoso central yugular derecho con extremo distal en vena cava superior. Sonda enteral avanzada a abdomen.

Impresión:
Examen limitado en su interpretación, sin hallazgos evidentes de tromboembolismo pulmonar. Aumento del derrame pleural bilateral y de las atelectasias basales derechas.